TC de tórax
Hallazgos: Tráquea y bronquios permeables de calibre conservado. Parénquima sin focos de condensación o nódulos sospechosos. Pleural normal. Aorta de trayecto y calibre conservado. Arteria pulmonar normal. Corazón normal. Linfonodos hiliares y mediastínicos de tamaño normal. Esófago sin alteraciones. Estructura ósea sin lesiones. Pared torácica sin hallazgos.
Impresión: Sin evidencia de diseminación torácica.